Tomografía computada de tórax
Descripción de hallazgos: Cáncer de recto etapa IV, se compara con examen de mayo de 2019. Hallazgos. Vía aérea principal permeable. Leve dilatación bronquiolar bibasal. No se observa focos de condensación. Los nódulos pulmonares que se controlan no han variado significativamente, el mayor de 12 mm en el segmento apicoposterior de lóbulo superior izquierdo. No se observa derrame pleural. Grandes vasos mediastínicos permeables y de calibre normal, con algunas placas de ateroma parietales en aorta descendente. Corazón de tamaño normal, no se observa derrame pericárdico. Calcificaciones coronarias. Muy pequeños nódulos tiroideos hipodensos bilaterales. Linfonodos mediastínicos de tamaño normal. Reservorio de quimioterapia subcutáneo pectoral derecho, con extremo de catéter en vena cava superior. Sin lesiones óseas de carácter agresivo.
Impresión: Nódulos pulmonares bilaterales sin cambios. Ateromatosis aortocoronaria. Nódulos tiroideos.